Descripción de hallazgos: Tráquea y bronquios permeables. Signos de enfermedad pulmonar intersticial fibrosa, caracterizada por opacidades lineales y irregulares de predominio periférico, bronquiectasias y bronquioloectasias por tracción. Tenue aumento de densidad en vidrio esmerilado en las mismas zonas de fibrosis. Escasas imágenes de panalización. No se observan focos de condensación ni nódulos sospechosos. Opacidad nodular basal izquierda de aspecto benigno. Superficies pleurales normales. Grandes vasos de trayecto y calibre normal. Aterosclerosis aórtica. Corazón de tamaño normal. Leve cantidad de líquido pericárdico. Linfonodos hiliares y mediastínicos de tamaño normal.
Impresión: Enfermedad pulmonar intersticial fibrosa secundaria a colagenopatía.